Informe de TC de tórax
Antecedentes clínicos: Shock séptico de foco abdominal.
Descripción de hallazgos: Traquea y bronquios principales permeables. Tubo orotraqueal con su extremo a 4 cm de la carina. Se observan pulmones mejor insuflados que en examen previo, principalmente segmentos superiores de lóbulos inferiores bilaterales y segmentos basales de lóbulo inferior izquierdo. Se observa regresión de la condensación del segmento posterior del LSD, persistiendo pequeñas áreas de condensación paracisurales y peribronquiales. Moderado derrame pleural bilateral, mayor a derecha, de menor cuantía que en examen previo, persistiendo atelectasia de segmentos basales de lóbulo inferior derecho. Nódulos pulmonares sólidos calcificados en lóbulo superior izquierdo y língula, sin cambios. Vasos mediastínicos de trayecto y calibre conservado. No se observan linfonodos mediastínicos mayores a 10mm. Corazón de tamaño normal. Pericardio sin alteraciones Placas ateromatosas calcificadas arco y aorta descendente. Catéter de diálisis yugular derecho con su extremo a nivel aurícula derecha. Fracturas costales derechas consolidadas.
Impresión: Disminución del derrame pleural bilateral y condensación de los lóbulos inferiores. Pequeños focos de condensación peribronquiales multifocales.